Tomografía computada de tórax

Hallazgos:
Imágenes de enfisema centro-lobulillar en ambos pulmones, distribuidos preferentemente en los lóbulos superiores. Nódulos calcificados en el segmento apicoposterior del lóbulo superior izquierdo, de 13 mm y otro de 5 mm Nódulos calcificados en el segmento superior del lóbulo inferior izquierdo de 5 y 6 mm de diámetro. Nódulo paracisural calcificado de 2 mm de diámetro en el segmento basal anterior del lóbulo inferior derecho. Nódulo solido de 2 mm de diámetro en el segmento lateral del lóbulo medio. El árbol traqueobronquial principal se observa permeable. En mediastino se observa algunos linfonodos paratraqueales y aorto pulmonares, todos menores de 10 mm en el eje menor. Las estructuras vasculares mediastínicas se observan de trayecto y calibre normal. Cámaras cardíacas de tamaño normal. No se observa derrame pleural. No se observa derrame pericárdico.

Impresión diagnóstica:
Enfisema pulmonar centrolobulillar. Nódulos pulmonares sólidos calcificados, de aspecto benigno. Nodulo de 2 mm de naturaleza indeterminada.